TC de tórax
Hallazgos: Árbol traqueo-bronquial principal permeable. No se observa imágenes de condensación ni nódulos sospechosos. Atelectasia parcial del lóbulo inferior izquierdo. Leve derrame pleural izquierdo. Ya no se observa derrame pleural a derecha. Pericardio sin alteraciones. Corazón de tamaño normal. Grandes vasos mediastínicos de trayecto y calibre normales. Placas ateroma parcialmente calcificados del arco aórtico. Menor calibre de la vena yugular izquierda que puede reflejar trombosis crónica. Catéter epicutáneo izquierdo con extremo distal en vena cava superior. No se observa linfonodos mediastínicos aumentados de tamaño. Hernia hiatal, con líquido adyacente. Varices en el tercio inferior del esófago. Fracturas no desplazadas de arcos costales anteriores derechos. Aumento de la cifosis dorsal. Espondilosis dorsal.
Impresión: Atelectasia basal izquierda. Leve derrame pleural izquierdo. Ateromatosis aórtica. Varices esofágicas. Hernia hiatal.